Tomografía computada de tórax

Hallazgos:
Árbol traqueo-bronquial principal permeable. Leve ascenso del hemidiafragma derecho, atelectasias subsegmentarias en lóbulo medio y lóbulo inferior derecho, sin cambios. No se observa focos de condensación ni nódulos de aspecto sospechoso. Grandes vasos mediastínicos de calibre y trayecto conservados. Placas ateromatosas calcificadas en aorta. Reservorio derecho de quimioterapia con catéter venoso subclavio con extremo distal insinuado en aurícula derecha. Corazón de tamaño normal. Calcificaciones en vasos coronarios. No se observa linfonodos mediastínicos aumentados de tamaño. No se identifica lesiones traumáticas ni destructivas en esqueleto torácico. Pequeña hernia hiatal. Pequeña calcificación en mama derecha. Tiroides aumentada de tamaño con nódulos hipodensos bilaterales de hasta 14 mm a derecha.

Impresión:
Estudio de seguimiento sin hallazgos de diseminación torácica de primario conocido. Ateromatosis aortocoronaria. Hernia hiatal. Bocio nodular.